TC de tórax
Hallazgos: Examen técnicamente adecuado, con buena opacificación de la arteria pulmonar y sus ramas. No se observan defectos de llene en el árbol arterial pulmonar compatibles con trombos. Tronco de la arteria pulmonar mide 28 mm de diámetro. Cámaras cardiacas de tamaño conservado, con relación VD/VI < 1. Ateromatosis calcificada de arterias coronarias. Grandes vasos mediastínicos de calibre y trayecto conservados. Ateromatosis calcificada aórtica y de vasos supraaórticos. Árbol traqueo-bronquial principal permeable. Pequeño divertículo traqueal de 2 mm posterolateral derecho. Engrosamiento difuso de paredes traqueobronquiales. No se observa imágenes de condensación ni nódulos mayores de 4 mm. Extenso enfisema panlobular de ambos lóbulos superiores y medio. Moderado enfisema paraseptal y centrolobulillar de ambos lóbulos inferiores. Bandas atelectásicas bibasales. Superficies pleurales y pericardio sin alteraciones. No se observan linfonodos mediastínicos aumentados de tamaño. Esqueleto torácico sin lesiones traumáticas ni infiltrativas evidentes.
Impresión: Examen sin evidencias de tromboembolismo pulmonar. Severo enfisema pulmonar con predominio en ambos lóbulos superiores.